TC de tórax

Descripción de hallazgos:
Árbol tráqueo-bronquial principal permeable. Grandes vasos mediastínicos de trayecto y calibre normal. No se observan imágenes de condensación. Atenuación en mosaico de distribución difusa, bilateral, con evidencia de atrapamiento aéreo en adquisición en espiración. Engrosamiento de de paredes bronquiales. Pequeños granulomas bilaterales. No se observa derrame pleural. No se observa linfonodos mediastínicos aumentados de tamaño. Corazón de tamaño normal.

Impresión diagnóstica:
Signos tomográficos de bronquiolitis constrictiva.